Tomografía computada de tórax
Hallazgos: Se obtiene contraste adecuado de la arteria pulmonar y sus ramas. No se observa defectos de llene sugerentes de trombo. El tronco de la arteria pulmonar se observa de calibre normal. Camaras cardiacas de tamaño normal. Relacion VD/VI menor a 1. Pequeño foco de condensación periférico en el segmento basal lateral del lobulo inferior izquierdo, asociado a algunas bandas atelectasicas en este lobulo. No se observa derrame pleural. No se observa linfonodos mediastinicos aumentados de tamaño. en el